TC DE TÓRAX
HALLAZGOS: Árbol traqueo-bronquial principal permeable. No se observa focos de condensación. Nódulos sólidos en el segmento anterior del lóbulo superior izquierdo (imagen 130 y 138), en el segmento lateral del lóbulo medio (imagen 192) sin cambios respecto a estudio previo. Nódulo sólido de 2 mm el segmento basal posterior del lóbulo superior derecho (imagen 128), que probablemente corresponda a un cruce vascular. No se observan nuevos nódulos sospechosos. Pequeña área focal periférica de vidrio esmerilado en el segmento lateral del lóbulo medio, inespecífico. Superficie pleural y pericárdica sin alteraciones. Corazón de tamaño normal. Grandes vasos mediastínicos de trayecto calibre conservados. No se observan linfonodos mediastínicos mayores de 10 mm. En el esqueleto torácico no se observan lesiones traumáticas ni destructivas.
IMPRESIÓN DIAGNÓSTICA: Nódulos pulmonares bilaterales sin cambios significativos. Área de vidrio esmerilado en el lóbulo medio, que puede corresponder a un foco inflamatorio.